Descripción de hallazgos:
Adecuada opacificación de la arteria pulmonar y de sus ramas, identificándose un defecto de llenado central en una rama subsegmentaria de la arteria pulmonar derecha hacia el segmento basal anterior, asociado a dilatación del vaso. Tronco de la arteria pulmonar mide 29 mm de diámetro (previamente 27 mm). Corazón de tamaño normal, con relación VD / VI conservada. Pericardio fino. Aorta torácica de calibre normal, con placas de ateroma calcificadas. Tráquea y bronquios principales permeables. Resolución de los focos de condensación de los lóbulos inferiores y aparición de nuevos focos de condensación en segmento anteriores de los lóbulos superiores, língula y lóbulo medio, posiblemente relacionado con la posición prono. Persisten las opacidades en vidrio esmerilado de todos los lóbulos pulmonares centrales y periféricas de leve menor densidad. No se observa derrame pleural. No se observan linfonodos mayores de 10 mm. Esqueleto tóracico sin lesiones traumáticas ni destructivas. Tubo traqueal lateral de 8 mm de la carina. Catéter venoso central de inserción periférica derecho con extremo insinuado en vena cava superior.

Impresión:
Tromboembolismo pulmonar subsegmentario, de aspecto agudo, sin signos de sobrecarga derecha. Resolución de condensación en lóbulos inferiores y aparición de condensaciones anteriores, posiblemente dado por la posición prono. Persisten opacidades en vidrio esmerilado de leve menor densidad. Resto del estudio sin cambios significativos.